TC DE TÓRAX
DESCRIPCIÓN DE HALLAZGOS: Árbol tráqueo-bronquial principal permeable. Arteria subclavia derecha aberrante, con tronco carotideo común izquierdo, compatible con variante anatómica. El origen de la subclavia mide 1.7 cm. Grandes vasos mediastínicos de trayecto y calibre normal. Pulmones bien insuflados, sin sombras de condensación ni nódulos. No se observa derrame pleural. No se observa linfonodos mediastínicos aumentados de tamaño. Corazón de tamaño normal. Espondilosis dorsal.
IMPRESIÓN: Examen sin evidencias de compromiso pulmonar de patología de base.